TC de tórax
Hallazgos: Adecuado contraste de arteria pulmonar y ramas principales. No se observa defectos de llene sugerentes de trombos de tipo agudo ni crónico. El tronco arterial pulmonar mide 30 mm. Las ramas para el LSD y LM tienen una morfología “espiroidea”, así como algunas ramas segmentarias del LID. Aumento de tamaño de las aurículas, especialmente de la izquierda. Relación de VD/VI menor a 1. Árbol traqueo-bronquial principal permeable. Pulmones adecuadamente insuflados, sin imágenes de condensación ni nódulos sospechosos.. Mínimo enfisema centrolobulillar bilateral. Superficies pleurales y pericardio sin alteraciones. Ateromatosis aortica calcificada leve. Vasos supraaórticos de trayecto algo elongado. No se observa linfonodos mediastínicos aumentados de tamaño. Esqueleto torácico sin lesiones traumáticas ni infiltrativas evidentes. Calcificaciones esplénicas.
Impresión: Sin evidencias de tromboembolismo pulmonar. Signos sugerentes de hipertensión pulmonar. Mínimo enfisema pulmonar. Cardiomegalia, con crecimiento de AI. Ateromatosis aórtica.